INFORME DE TC DE TÓRAX

DESCRIPCIÓN DE HALLAZGOS:
Vía aérea principal permeable. No se observa focos de condensación ni nódulos pulmonares. No se identifica derrame pleural. Grandes vasos mediastínicos permeables y de calibre conservado. Algunas placas de ateroma parcialmente calcificadas en la aorta descendente. Corazón de tamaño normal, leve cantidad de líquido pericárdico. Linfonodos cervicales inferiores izquierdos, mediastínicos paratraqueales superiores e inferiores derechos, retrocrurales bilaterales e hiliares derechos aumentados de tamaño hasta 22 mm en la región cervical inferior izquierda, de mayor tamaño que en examen previo, p.ej., el cervical izquierdo medía 15 mm y un linfonodo retrocrural derecho medía 11 mm y actualmente mide 13 mm. Pequeño nódulo hipodenso tiroideo izquierdo. Reservorio de quimioterapia en región pectoral derecha, con extremo distal de catéter en vena cava superior. No se observa lesiones óseas traumáticas o destructivas.

IMPRESIÓN:
Adenopatías cervicales inferiores izquierdas, mediastínicas bilaterales e hiliares derechas, de mayor tamaño que en examen previo. Mínimo derrame pericárdico. Ateromatosis aórtica. Pequeño nódulo tiroideo izquierdo.